Tomografía computada de tórax
Hallazgos: Examen técnicamente adecuado, con buena opacificación de la arteria pulmonar y sus ramas. No se observan defectos de llene en el árbol arterial pulmonar compatibles con trombos. Tronco de la arteria pulmonar de 31 mm de diámetro. Cámaras cardiacas de tamaño conservado, con relación VD/VI < 1. Grandes vasos mediastínicos sin alteraciones. No se observan linfonodos mediastínicos aumentados de tamaño. Derrame pleural bilateral de moderada cuantía, con discreto derrame cisural bilateral. Derrame pericárdico de escasa cuantía. Árbol traqueo-bronquial principal permeable. Parénquima pulmonar con engrosamiento septal hacia segmentos superiores y áreas de vidrio esmerilado peribroncovascular y parcheado. Condensación - atelectasia de ambos lóbulos inferiores. Esqueleto torácico sin lesiones traumáticas ni infiltrativas evidentes.
Impresión diagnóstica: Examen sin evidencias de tromboembolismo pulmonar. Algunos signos sugerentes de hipertensión pulmonar. Engrosamiento septal asociado a áreas de vidrio esmerilado, que pueden estar en contexto de edema intersticial, debiendo considerarse entre los principales diagnósticos diferenciales causas inflamatoria- infecciosa y focos de hemorragia alveolar. Correlacionar con clínica y antecedentes. Condensación - atelectasia de ambos lóbulos inferiores. Derrame pleural bilateral de moderada cuantía. Derrame pericárdico de escasa cuantía..